Informe de TC de tórax

Hallazgos:
Tráquea y bronquios permeables, de calibre normal. Nódulo pulmonar derecho de 6 mm sin cambios al comparar con estudios previos. Se observan también otras opacidades nodulares más pequeñas, también sin cambios. No se observa derrame pleural. Grandes vasos mediastínicos y corazón sin cambios. No se observan adenopatías hiliares o mediastínicas. Osteopenia. Cambios degenerativos de columna. No observo evidentes lesiones destructivas. Pequeño nódulo tiroideo izquierdo hipodenso de 8 mm.

Impresión diagnóstica:
Examen sin cambios significativos al comparar con estudio anterior.